Informe de TC de tórax
Hallazgos: Árbol tráqueo-bronquial principal permeable. No se observa nódulos pulmonares. No se observa derrame pleural ni neumotórax. Grandes vasos mediastínicos de trayecto y calibre normales. Linfonodos periesofágicos de hasta 8 mm. Corazón de tamaño normal.
Impresión: Linfonodos periesofágicos.